Hallazgos: Árbol traqueo-bronquial principal permeable con paredes bronquiales levemente engrosadas. Sin imágenes de condensación ni nódulos sospechosos. Aumento atenuación en vidrio esmerilado de distribución parcheada, peribroncovascular y algunos periféricos, asociado a opacidades lineales subpleurales, que se distribuyen en ambos pulmones, con predominio la regiones medias. No se observan bronquiectasias por tracción, panalización. Superficies pleurales y pericardio sin alteraciones. Corazón de tamaño normal. Calcificaciones en el anillo la válvula mitral. Grandes vasos mediastínicos de trayecto y calibres normales. Calcificaciones parietales en ramas supra-aórticas, arco aórtico y segmento descendente. Linfonodos paratraqueales derechos inferiores de hasta 13 mm. Nódulo tiroideo izquierdo de 22 mm. Esqueleto torácico con cambios degenerativos. Sin lesiones infiltrativas ni traumáticas evidentes
Impresión diagnóstica: Signos de enfermedad pulmonar intersticial con patrón inconsistente con neumonía intersticial usual (UIP). Puede ser secundaria al uso de nitrofurantoina. Ateromatosis aórtica